Informe de TC de tórax

Antecedentes:
Aspergilosis. A la toma no positivo puntos se compara con tomografía de 20 1 de febrero.

Hallazgos:
Examen en espiración. Tráquea y bronquios principales permeables. En el pulmón derecho persisten dos focos de vidrio esmerilado en el segmento anterior del lóbulo superior y peribronquiales en el lóbulo medio. El pulmón izquierdo se observa en gran parte atelectásico debido a un aumento del derrame pleural a este lado el cual se observa loculado hacia la pared lateral. Se ha desarrollado una condensación en el segmento apicoposterior que contacta en la cisura mayor y una condensación del segmento superior del LII se ha excavado. Esta última contacta con la atelectasia de los segmentos basales. Bandas atelectásicas en el LSI. A derecha el derrame pleural persiste de similar cuantía, moderado, sin signos de tabicación. Aorta torácica y arteria pulmonar sin variaciones. Vía venosa yugular izquierda en vena cava superior y catéter de hemodiálisis seno en vena en aurícula derecha. Corazón aumentado de tamaño principalmente de las aurículas. Leve derrame pericárdico. No se observan adenopatías hiliares o mediastínicas. Estructura ósea sin lesiones destructivas.

Impresión:
Aumento del derrame pleural izquierdo y loculación del derrame. Condensación excavada en el lóbulo inferior izquierdo. Foco de condensación superior izquierdo que no estaba presente previamente. Atelectasias pulmonares bilaterales, mayor a izquierda.